Informe de TC de tórax
Hallazgos: Árbol tráqueo-bronquial principal permeable. Grandes vasos mediastínicos de trayecto y calibre normal. Pulmones bien insuflados, sin imágenes de condensación. Tenues opacidades en vidrio esmerilado bibasales, de predominio izquierdo, asociado a tenues densidades centrilobulillares y varios quistes bilaterales, de pared fina, el mayor de 10mm en el segmento superior del LID. No se observa derrame pleural. Adenopatías hiliares bilaterales, pretraqueales y subcarinales de hasta 15 mm. Corazón de tamaño normal. Pequeña hernia hiatal.
Impresión: Adenopatías hiliares y mediastínicas bilaterales, asociadas a enfermedad pulmonar difusa con vidrio esmerilado y quistes aislados. Considerar la posibilidad de desorden linfoproliferativo. El compromiso pulmonar puede corresponder a neumonía intersticial linfocítica.